Informe de TC de tórax

Descripción de hallazgos:
Vía aérea central permeable. Tubo endotraqueal con extremo distal a 38 mm de la carina. Derrame pleural de leve mayor cuantía respecto a examen anterior, con atelectasias adyacentes. No se observa neumotórax. No se aprecian focos de condensación ni nódulos sospechosos. Corazón de tamaño normal. Grandes vasos mediastínicos de trayectos conservados, sin cambios significativos. Catéter venoso central derecho (2), ambos con extremo distal en vena cava superior. Tronco de la arteria pulmonar prominente, mide 36 mm, sin variaciones significativas. Formación de aspecto quístico paratraqueal derecha, de menor tamaño que en examen anterior, actualmente mide hasta 27 mm. No se observan linfonodos mediastínicos aumentados de tamaño. Hernias diafragmáticas y hiatal por deslizamiento sin cambios. Sonda enteral (2) avanzada a abdomen. Esqueleto torácico sin lesiones destructivas. Tiroides con parénquima heterogéneo.

Impresión:
Derrame pleural bilateral de mayor cuantía respecto a examen anterior. Formación quística paratraqueal derecha de menor tamaño. Resto del estudio sin otros cambios significativos para consignar.